Descripción de hallazgos:
Árbol traqueo-bronquial principal permeable. No se observa focos de condensación. Lesión nodular en el segmento posterior del lóbulo superior derecho (imagen 157) de 3 mm, sin cambios. Pequeñas lesiones quísticas residuales, anteriormente descritas, en el segmento posterior del lóbulo superior derecho (imagen 179) en el segmento ápico posterior del lóbulo superior izquierdo (imagen 149), en la língula (imagen 180) y en el segmento basal lateral del lóbulo inferior izquierdo (imagen 265), sin variaciones significativas con respecto al estudio previo. No han aparecido nódulos pulmonares. Superficies pleurales y pericárdica sin alteraciones. Corazón de tamaño normal. Grandes vasos mediastínicos de calibre y trayecto normales. Filtro de vena cava inferior. Lesiones quísticas supraclaviculares izquierdas de significativo menor tamaño en este estudio sin contraste, mide aproximadamente 24 mm y previamente medía 39 mm. No se observa otros linfonodos mediastínicos aumentados de tamaño. Nódulo retrocrural derecho de baja densidad (-11 UH), sin cambios, puede corresponder a linfonodo hipodenso o a cisterna linfática. Esqueleto torácico sin lesiones traumáticas ni infiltrativas evidentes. Reservorio de quimioterapia en región pectoral izquierda y catéter con extremo distal insinuado en la aurícula derecha.

Impresión:
Importante disminución de tamaño de las lesiones supraclaviculares izquierdas. Resto del estudio sin variaciones significativas.